TC DE TÓRAX
DESCRIPCIÓN DE HALLAZGOS: Examen técnicamente adecuado, con buena opacificación de la arteria pulmonar y sus ramas. No se observan defectos de llene en el árbol arterial pulmonar compatibles con trombos. Tronco de la arteria pulmonar de 26 mm de diámetro. Cámaras cardiacas de tamaño conservado, con relación VD/VI menor a 1. Superficie pericárdica sin alteraciones. Grandes vasos mediastínicos de calibre normal. No se observan linfonodos mediastínicos ni axilares aumentados de tamaño. Derrame pleural bilateral, de moderada cuantía a derecha y leve a izquierda. Árbol traqueo-bronquial principal permeable. Pulmones poco insuflados. No se observan focos de condensación ni nódulos sospechosos mayores de 6 mm. En el esqueleto torácico no se observan lesiones óseas destructivas. En los cortes visibles de abdomen se observa leve cantidad de líquido peri hepática y periesplénico.
IMPRESIÓN DIAGNÓSTICA: Examen sin evidencias de tromboembolismo pulmonar. Derrame pleural bilateral, de moderada cuantía a derecha y leve a izquierda. Leve cantidad de líquido perihepático y periesplénico.